Hallazgos:
Árbol traqueo bronquial principal permeable. Pulmones adecuadamente insuflados, no se observa focos de condensación. No se observa nódulos pulmonares de carácter sospechoso. Gran masa mamaria derecha de 67 x 58 x 91 mm en ejes anteroposterior, transversal y longitudinal respectivamente, con realce heterogéneo, presenta áreas quísticas, alcanza el plano cutáneo y deforma la pared torácica, de mayor tamaño. No se visualizan linfonodos mayores a 10 mm en mediastino. En zona axilar derecha se visualiza adenopatías, la más grande de 19 x 15 mm, con un comportamiento similar a la lesión mamaria, sin cambios respecto a estudio previo. Pleura y pericardio sin lesiones. Corazón de tamaño normal. Grandes vasos mediastínicos de tamaño y trayecto normal. Espondilosis dorsal, resto del esqueleto torácico sin alteraciones.

Impresión:
Masa mamaria derecha neoplásica de leve mayor tamaño y adenopatías axilares derechas, estables.